Hallazgos: Árbol traqueo-bronquial principal permeable. No se observa imágenes de condensación. Cicatriz pulmonar con material de sutura en vértice izquierdo, sin nódulos a este nivel. Nódulo sólido de 5 mm del segmento basal lateral del LID (imagen 223), sin cambios. Opacidad nodular plana del segmento basal anterior del LID de 8 mm (imagen 195), sin variaciones. Pequeño nódulo en vidrio esmerilado de 3 mm periférico en el segmento superior del lóbulo inferior derecho (imagen 164), sin cambios. Enfisema pulmonar paraseptal y centrolobulillar moderado, con bulas subpleurales en lóbulos superiores, sin cambios. Superficies pleurales y pericardio sin alteraciones. Corazón de tamaño normal. Stent en arteria CD. Grandes vasos mediastínicos de trayecto y calibre normales. Ateromatosis cálcica aórtica. No se observa linfonodos mediastínicos aumentados de tamaño. Esqueleto torácico sin lesiones traumáticas ni infiltrativas evidentes. Reservorio de quimioterapia en región pectoral derecha, con extremo distal en vena cava superior.
Impresión diagnóstica: Nódulos pulmonares derechos, sin cambios. Enfisema pulmonar. Ateromatosis aórtica.